TOMOGRAFÍA COMPUTADA DE TÓRAX
HALLAZGOS: Examen técnicamente adecuado, con buena opacificación de la arteria pulmonar y sus ramas. No se observan defectos de llene en el árbol arterial pulmonar compatibles con trombos. Tronco de la arteria pulmonar de calibre normal ( 22 mm) Cámaras cardiacas de tamaño conservado, con relación VD/VI < 1. Aorta de trayecto y calibre normal. Ateromatosis aórtica. Árbol traqueo-bronquial principal permeable, con engrosamiento de las paredes bronquiales. Focos de condensación y en vidrio esmerilado, bilaterales, de distribución peribroncovascular y periférica, el mayor en el segmento apical del lóbulo inferior derecho, asociado a opacidades centrolobulillares con disposición en árbol en brote en ambos lóbulos inferiores. Escaso enfisema paraseptal y centroacinar en los lóbulos superiores. No se observan nódulos pulmonares sospechosos. Adenopatoas subaórtica y subcarinal de 10 y 10.4 mm de diámetro menor. Superficies pleurales y pericardio sin alteraciones. Aumento de volumen difuso de la glándula tiroides
IMPRESIÓN: Examen sin evidencias de tromboembolismo pulmonar. Hallazgos compatibles con neumonia multifocal. Enfisema pulmonar leve